DESCRIPCIÓN DE HALLAZGOS: Adecuado contraste de la arteria pulmonar, sin defectos endoluminales sugerentes de tromboembolismo. Tráquea y bronquios de calibre normal, permeables. Derrame pleural bilateral leve. Atelectasia parcial de los lóbulos inferiores. No se identifica áreas de condensación ni nódulos de morfología sospechosa. Corazón de tamaño normal. Aorta y arteria pulmonar de calibre conservado. No se han agregado adenopatías en mediastino. Escaso neumomediastino. Aumento de la densidad del tejido adiposo y líquido laminar en el mediastino anterior, en contexto postquirúrgico. No se observa colecciones mediastínicas. Cambios postquirúrgicos en la pared torácica anterior, con material de sutura metálico esternal. Leve enfisema y aumento de volumen y densidad de partes blandas de la pared torácica anterior, también en contexto de cambios postquirúrgicos que se extienden a la pared abdominal superior. No se han agregado lesiones óseas destructivas.
IMPRESIÓN: Examen sin evidencias de tromboembolismo pulmonar. Cambios quirúrgicos de la pared torácica anterior y del mediastino anterior. Leve derrame pleural bilateral y atelectasias bibasales.